INFORME DE TC DE TÓRAX
HALLAZGOS: Tráquea y bronquios principales permeables. Engrosamiento bronquial difuso. Enfermedad pulmonar difusa fibrosante caracterizada por panal, bronquiectasias por tracción, engrosamiento septal liso y retículo intralobulillar, hallazgos que se distribuyen de forma predominantemente periférica y de predominio anterior y de lóbulos superiores. No se observa focos de condensación pulmonar. No se observa nódulos sospechosos. Superficie pleural y pericárdica sin alteraciones relevantes. Corazón de tamaño aumentado a expensas del ventrículo derecho. El tronco de la arteria pulmonar se observa aumentado de calibre, mide 35 mm. Como variante anatómica se observa un origen común del tronco braquiocefálico y la arteria carótida izquierda. No se visualiza claramente las venas yugulares internas y hay algunas colaterales venosas en la pared torácica a derecha, ¿trombosis crónica?. Adenopatía paratraqueal inferior izquierda 14 mm y adenopatías axilares izquierdas de hasta 17 mm. Espondilosis dorsal. Leve dilatación del esófago intratorácico. Aumento de tamaño del lóbulo tiroideo izquierdo con pequeños nódulos.
IMPRESIÓN DIAGNÓSTICA: Enfermedad pulmonar difusa fibrosante con patrón compatible con UIP. Dado el predominio anterosuperior del compromiso pulmonar y la asociación con signos tomográficos de hipertensión pulmonar, considerar causa secundaria (no idiopática). Adenopatías mediastínica y axilares izquierdas, inespecíficas. Leve dilatación del esófago intratoracico. Bocio nodular.